Hallazgos: Se obtuvo buena representación del tronco y las ramas de la arteria pulmonar. No se observan defectos de llenado sugerentes de trombos. Calibre del tronco de la arteria pulmonar alcanza 2,3 cm. La relación entre el diámetro del ventrículo derecho y el ventrículo izquierdo es menor a 1. No se observa derrame pericardico. Focos de condensación bibasales asociados a bandas atelectásicas subsegmentarias y bronquiectasias cilíndricas por tracción. Banda atelectásica del lóbulos superior derecho asociado a bronquiectasia cilíndrica por tracción. El calibre de las arterias bronquiales se encuentra dentro de lo normal. Incidentalmente Se observa un higado con caudado prominente y contorno irregular
Impresión: Examen negativo para TEP. Focos de condensación bibasales asociados a atelectasias subsegmentarias y bronquietasias por tracción. Banda telectasica del lóbulo superior derecho asociado a bronquiectasia por tracción. Hallazgos compatibles con daño hepático cronico.